TC DE TÓRAX
HALLAZGOS: Árbol tráqueo-bronquial principal permeable. Grandes vasos mediastínicos de trayecto y calibre normal. Calcificaciones parietales aórticas y en el plano valvular aórtico. Enfisema centrilobulillar y paraseptal, de predominio en lóbulos superiores. Pulmones bien insuflados, sin imágenes de condensación. Nódulo sólido de 4 mm en el segmento basal lateral del LII, nódulo de 2 mm en el segmento lateral del lóbulo medio y nódulo sólido de 3 mm en el segmento posterior del LSD. Foco de relleno alveolar parcial en la periferia del LSD en relación al segmento anterior. No se observa derrame pleural. No se observa linfonodos mediastínicos aumentados de tamaño. Corazón de tamaño normal.
IMPRESIÓN DIAGNÓSTICA: Enfisema pulmonar. Nóulos pulmonares de naturaleza indeterminada. El foco descrito en el LSD podría ser de origen inflamatorio. Se sugiere control. Ateromatosis aórtica.